INFORME DE TC DE TÓRAX

ANTECEDENTES CLÍNICOS:
Hipertensión pulmonar en estudio.

DESCRIPCIÓN DE HALLAZGOS:
Significativo aumento de calibre del tronco de la arteria pulmonar, mide 40 mm en este control. Dilatación de arterias segmentarias y aspecto arrosariado. En el territorio vascular pulmonar no se observan defectos de llene que sugieran trombos. No hay evidencia de estenosis arterial pulmonar. Aorta de trayecto y calibre conservado. Placas de ateroma en la pared aórtica. Hipertrofia ventricular derecha. Vía venosa en aurícula derecha. Linfonodos hiliares y mediastínicos de tamaño normal. Tráquea y bronquios permeables. Enfisema pulmonar. En el lóbulo superior persisten cambios cicatriciales y lesión excavada con una formación nodular en su interior descrita previamente. Se ha resuelto una pequeña condensación basal posterior derecha. No se observa derrame pleural. Estructura ósea sin lesiones.

IMPRESIÓN:
Sin evidencia de tromboembolismo pulmonar. Signos de hipertensión pulmonar. Resto del estudio sin variaciones.